TC de tórax
Descripción de hallazgos: Tráquea y bronquios principales permeables. Pulmones adecuadamente insuflados, sin imágenes de condensación. Finas opacidades reticulares subpleurales en lóbulos inferiores sin modificación significativa tras adquisición en decúbito prono. No se observa panalización. Nódulo pulmonar sólido de 4 metro (imagen 148) en segmento superior del lóbulo inferior izquierdo. Enfisema pulmonar paraseptal aislado. Superficies pleurales sin alteraciones. Corazón de tamaño normal. Calcificación valvular aórtica. Grandes vasos mediastínicos de trayecto y calibre normales. Ateromatosis calcificada aórtica. No se identifica linfonodos mediastínicos aumentados de tamaño. Esqueleto torácico sin lesiones traumáticas ni de aspecto agresivo. Reservorio de quimioterapia en hemitórax derecho con extremo distal de catéter en vena cava superior.
Impresión: Pequeño nódulo pulmonar izquierdo de naturaleza indeterminada. Las opacidades reticulares de los lóbulos inferiores sugieren enfermedad pulmonar intersticial inicial, considerar toxicidad por drogas.